TC de tórax
Hallazgos: Vía aérea principal permeable. Focos de condensación central en el lóbulo medio y peribroncovascular en el segmento basal lateral del lóbulo inferior derecho. Estabilidad de los pequeños nódulos pulmonares del lóbulo inferior derecho. No han aparecido otros nódulos. No se identifica derrame pleural. Grandes vasos mediastínicos de calibre normal. Reservorio de quimioterapia en región pectoral izquierda, con extremo distal de catéter en vena cava superior. Corazón de tamaño normal. Mínima cantidad de líquido pericárdico. No se observa adenopatías. Esqueleto torácico sin lesiones destructivas. Nódulo hipodenso tiroideo derecho de aproximadamente 15 mm.
Impresión: Focos de condensación pulmonares derechos, posiblemente de origen inflamatorio - infeccioso. Pequeños nódulos pulmonares del lóbulo inferior derecho, sin variaciones. Nódulo tiroideo derecho.